Tomografía computada de tórax
Hallazgos: Árbol traqueobronquial principal permeable. Enfisema centrolobulillar de predominio apical bilateral y paraseptal de predominio hacia segmentos medios. Presencia de panalización, de predominio hacia el LID, de distribución subpleural en el eje axial, con gradiente hacia las bases en el eje céfalo caudal, asociado a bronquiectasias y bronquiolectasias por tracción, que impresiona de sólo leve mayor cuantía que en examen de Septiembre de 2014. Moderado engrosamiento peribroncovascular hacia el LID e imágenes densas en su interior sugerentes de ocupación de la vía aérea distal y opacidades de relleno alveolar en la periferia. Pleura y pericardio sin alteraciones. Corazón de tamaño conservado. Placas ateromatosas a nivel de la aorta, arterias coronarias y vasos supraaórticos, algunas de ellas calcificadas. Grandes vasos mediastínicos de trayecto conservado. La aorta ascendente en la raiz mide 42 mm y en la porción tubular 45 mm. El tronco de arteria pulmonar mide 25 mm. Adenopatía paratraqueal derecha. No se observan lesiones óseas traumáticas ni destructivas en estas proyecciones.
Impresión diagnóstica: EPD con patrón de UIP asociado a enfisema de leve mayor cuantía con respecto a examen previo. Hallazgos sugerentes de cuadro inflamatorio agudo sobreagregado basal derecho. Dilatación de la aorta ascendente. Ateromatosis aórtica, coronaria y de vasos supraaórticos.